Hallazgos:
Vía aéreaa central permeable. No se observa imagen de condensación. No se observa derrame pleural ni neumotórax. Grandes vasos mediastínicos de trayecto y calibre normales. Corazón de tamaño normal. Linfonodos mediastínicos de tamaño normal. Leve derrame pericárdico. Hernia hiatal por deslizamiento con ascenso de parte del fondo gástrico al tórax.

Impresión diagnóstica:
Leve derrame pericárdico. Hernia hiatal por deslizamiento.